Informe de TC de tórax
Descripción de hallazgos: Adecuado contraste de arteria pulmonar y ramas segmentarias. Se observa defectos de llene sugerentes de trombos que ocupan parcialmente el lumen de ramas subsegmentarias del LSD y LM. Arteria pulmonar aumentada de calibre, mide 42 mm a nivel del tronco. Imagen de ductus permeable, de 2 mm., con imágenes lineales hipodensas por el lado pulmonar. Cámaras cardiacas de tamaño conservado, sin desviación de septo y con relación VD/VI menor a 1. Aorta ascendente aumentada de calibre hasta 37 mm. Placas de ateroma calcificadas en aorta y arterias coronarias. Persiste imagen de relleno alveolar nodular hipodensa en el núcleo del lóbulo inferior izquierdo, amputando el bronquio de los segmentos basales posterior y lateral, asociado condensación atelectásica a distal. Nódulos pulmonares bilaterales sin cambios. Leve derrame pleural izquierdo de mayor cuantía que en examen previo. Engrosamiento pleural a nivel del receso costofrenico posterior izquierdo y del peritoneo adyacente. No se observa linfonodos mediastínicos aumentados de tamaño. Aplastamiento de cuerpo vertebral T9.
Impresión diagnóstica: Imágenes de tromboembolismo pulmonar, probablemente no reciente, de ramas subsegmentarias a derecha. Ductus permeable y signos de hipertensión pulmonar. Lesión pulmonar central del lóbulo inferior izquierdo de aspecto neoplásico, sin cambios. Leve derrame pleural izquierdo asociado a engrosamiento pleural y peritoneal izquierdo sin variaciones. Nódulos pulmonares bilaterales sin cambios. Aplastamiento de cuerpo vertebral T9.